Hallazgos:
Árbol traqueo-bronquial principal permeable. Pulmones adecuadamente insuflados, sin imágenes de condensación. Se observan dos nódulos de 3 mm en el segmento basal lateral del lóbulo inferior izquierdo que no presentarían cambios según descripción de estudio anterior Superficies pleurales y pericardio sin alteraciones. Corazón de tamaño normal. Aorta torácica y arteria pulmonar de calibre conservado. Linfonodo hiliar izquierdo, inmediatamente superior a la aurícula izquierda, de 9 mm de diámetro mayor. Esqueleto torácico sin lesiones.

Impresión:
Nódulos pulmonares de aspecto inespecífico, estables.